Tomografía computada de tórax
Descripción de hallazgos: Traquea y bronquios principales permeables, con algunas secreciones en su lumen. Opacidades lineales e irregulares periféricas en lóbulos superiores y segmento superior del lóbulo inferior derecho. Bandas atelectásicas bibasales. No se observan imágenes de condensación, derrame pleural ni nódulos sospechosos. No se observan linfonodos mediastínicos mayores de 10 mm. Corazón de tamaño normal. Calcificaciones coronarias. Grandes vasos mediastínicos de trayecto y calibre normal. Algunas placas parietales calcificadas en arco aórtico. En el cuerpo vertebral de L1 se observa una lesión osteolítica de bordes escleróticos, bien definidos, de aspecto no agresivo, que mide 19 mm, con aspecto de nódulo de Schmorl. No se observan fracturas en columna torácica ni porciones visibles de columna lumbar en ventana ósea. Calcificación del 3 mm en el lumen del fondo vesicular.
Impresión: Examen sin evidencias de lesión ósea traumática. Lesión osteolítica de aspecto no agresivo en cuerpo vertebral de L1, probablemente corresponde a un nódulo de Schmorl. Escasos cambios fibróticos pulmonares bilaterales. Colelitiasis.